Antecedentes clínicos: Síndrome febril. CA de colon operado.
Descripción de hallazgos: Tráquea y bronquios permeables. Leve engrosamiento bronquial bilateral. Enfisema pulmonar centrolobulillar mayor en la regiones superiores. No se observan focos de condensación. Atelectasias basales posteriores bilaterales. Derrame pleural marginal izquierdo. Aorta torácica de calibre conservado. Placas de ateroma en la pared aórtica, principalmente distribuidas en el cayado y los troncos supraaórticos. Arteria pulmonar de calibre normal. Vías venosas en vena cava superior. Corazón con prominencia de cavidades derechas. No se observan adenopatías hiliares o mediastínicas. Sonda enteral avanzada al abdomen. Linfonodos cervicales inferiores y axilares normales. No se observan lesiones óseas destructivas o infiltrativas.
Impresión diagnóstica: Examen sin hallazgos sugerentes de un compromiso infeccioso en el tórax. Enfisema pulmonar Atelectasias basales.